HALLAZGOS: Arbol traqueobronquial principal permeable. Estructuras vasculares mediastínicas sin alteraciones. No se observan linfonodos mediastínicos aumentados de tamaño. Cámaras cardiacas de tamaño normal. Calcificaciones en arterias coronarias. Calcificaciones en el arco aórtico. Nódulo de 9,4 mm de diámetro en el segmento posterior del lóbulo superior derecho en situación periférica adyacente a la cisura mayor, con zonas hipodensas en su espesor que no alcanzan al rango de densidad grasa. Tras la administración de contraste se observa captación del medio de contraste con incremento de aproximadamente 10 UH. Nódulo de 2 mm de diámetro en el segmento ápico-posterior del lóbulo superior izquierdo. Nódulo de 2 mm de diámetro en el segmento anterior del lóbulo superior derecho. Nódulo de 3 mm de diámetro en el segmento anterior del lóbulo superior derecho. Densidades reticulares periféricas en el parénquima pulmonar del lóbulo inferior derecho adyacente a gruesos osteofitos vertebrales, compatibles con fenómenos de fibrosis secundaria a éstos últimos. Cámaras cardiacas de tamaño normal.
IMPRESIÓN DIAGNÓSTICA: Nódulos pulmonares de naturaleza indeterminada, el mayor de 9 mm de diámetro en el segmento posterior del lóbulo superior derecho. Ateromatosis cálcica aórtica y coronaria.